Descripción de hallazgos: Adecuada representación del tronco y las ramas de la arteria pulmonar, no se observa imágenes de trombo hasta el nivel segmentario. El tronco de la arteria pulmonar presenta un calibre de 2.7 cm. La relación ventrículo derecho - ventrículo izquierdo es menor a 1. Aorta de calibre normal, con calcificaciones en el arco y las arterias coronarias. Corazón de tamaño normal. No observo alteraciones pericárdicas. En el parénquima pulmonar no se observa focos de condensación, bandas atelectásicas bibasales. Granuloma calcificado de 12 mm del lóbulo inferior derecho, asociado a adenopatías hiliares derechas calcificadas. No observo derrame pleural.
Impresión: Examen negativo para tromboembolismo pulmonar actual. Atelectasias subsegmentarias bibasales.